INFORME DE TC DE TÓRAX
DESCRIPCIÓN DE HALLAZGOS: En el territorio vascular pulmonar se observan defectos de llene segmentarios en ambos pulmones, más numerosos en el pulmón derecho, compatible con trombos. El tronco de la arteria pulmonar mide 28 mm. Corazón aumentado de tamaño. La relación ventrículo derecho-ventrículo izquierdo es menor de 1, sin embargo las cámaras cardíacas derechas también están dilatadas. No se observa reflujo a vena cava inferior significativo. Aorta torácica de trayecto y calibre conservado. Placa de calcio en la pared aórtica y en arterias coronarias. Linfonodos hiliares y mediastínicos de tamaño normal. Tubo traqueal bien situado. Condensación y atelectasia en ambos lóbulos inferiores en las regiones posteriores. No hay evidentes hallazgos de edema intersticial. No se observa derrame pleural. No se observan lesiones óseas destructivas.
IMPRESIÓN DIAGNÓSTICA: Hallazgos compatibles con tromboembolismo pulmonar. Condensación y atelectasia en las regiones posteriores de ambos lóbulos inferiores. Cardiomegalia global. Arterio-esclerosis aórtica y coronaria.